Tomografía computada de tórax
Hallazgos: Vía aérea principal permeable. No se identifican imágenes de condensación ni nódulos pulmonares sospechosos mayores de 3 mm. Pequeño nódulo parcialmente calcificado de 2 mm en segmento basal lateral del lóbulo inferior izquierdo, benigno. Superficie pleural y pericardio sin alteraciones. Corazón de tamaño normal. Grandes vasos mediastínicos de trayecto y calibre conservados. Finas calcificaciones parietales en arco aórtico. No se observan adenopatías mediastínicas, hiliares ni axilares. Esqueleto torácico sin lesiones de aspecto infiltrativo. Cambios degenerativos de la columna torácica.
Impresión: Estudio negativo para diseminación torácica. Mínima ateromatosis aortica.